Tomografía computada de tórax
Hallazgos: Tráquea y bronquios principales permeables y de calibre normal. En el territorio vascular pulmonar no se observan defectos de llene que sugieran tromboembolismo actual o antiguo. La relación ventrículo derecho - ventrículo izquierdo es menor de 1. Corazón aumentado de tamaño a expensas principalmente de las cavidades izquierdas. El tronco de la arteria pulmonar mide 3.4 cm. En el parénquima pulmonar no se observan nódulos. Hay escasos septos engrosados en ambos pulmones y leve engrosamiento de paredes bronquiales en las regiones centrales. Disminución de volumen y foco de ocupación del espacio aéreo en el segmento lateral del lóbulo medio, de aspecto residual. Banda atelectásica en el segmento lingular inferior. Leve derrame pleural derecho. Linfonodos mediastínicos numerosos, todos ellos menores de 1 cm. Ateromatosis aórtica. Tiroides difusamente aumentada de tamaño.
Impresión diagnóstica: Examen negativo para tromboembolismo pulmonar. Cardiomegalia con elementos sugerentes de insuficiencia cardíaca. Signos de hipertensión pulmonar. Leve derrame pleural derecho. Ateromatosis aórtica y de arterias coronarias. Bocio.